Tomografía computada de tórax
Hallazgos: Tráquea y bronquios de calibre normal, permeables. Incremento de tamaño de nódulo sólido en segmento anterior de lóbulo superior izquierdo de 16 mm (imagen 86) siendo previamente de 8 mm. Diminución de tamaño algunos nódulos pulmonares izquierdos, miden 4 mm (img 86, 112, 180), previo de hasta 7 mm. No son visibles restantes nódulos pulmonares bilaterales descritos en estudio previo. Rebordes pleurales lisos. Corazón de tamaño normal. Arteria pulmonar de calibre conservado. Aorta de calibre y trayecto normales. Catéter de quimioterapia yugular izquierdo con extremo distal en vena braquiocefálica izquierda. No se han agregado adenopatías mediastínicas ni axilares. Nódulo mamario derecho con compromiso del músculo pectoral mayor, de 26 mm (previo 28 mm). No se han agregado lesiones óseas destructivas. Colelitiasis.
Impresión diagnóstica: Incremento de tamaño de un nódulo en lóbulo superior izquierdo y diminución de tamaño y desaparición de otros nódulos pulmonares bilaterales. Discreta disminución del tamaño de Tu mamario derecha con compromiso pectoral. Colelitiasis.